Tomografía computada de tórax

Antecedentes clínicos:
Enfermedad de Niemann-Pick tipo B. Estudio pre- trasplante hepático.

Hallazgos:
Tráquea y bronquios permeables. Extenso engrosamiento septal de contorno liso y vidrio esmerilado bilateral, con predominio en las regiones inferiores. Patrón en empedrado en las bases pulmonares. Algunos nódulos calcificados de hasta 9 mm. No se observan focos de condensación o nódulos sólidos mayores de 3 mm. No se observa derrame pleural. Aorta torácica y arteria pulmonar de calibre conservado. Corazón de tamaño normal. Linfonodos mediastínicos levemente aumentados de tamaño. Timo levemente aumentado de tamaño. No se observan adenopatías cervicales inferiores y/o axilares. Estructura ósea sin lesiones destructivas o infiltrativas.

Impresión:
Hallazgos tomográficos concordantes con enfermedad de Niemann-Pick.